TC DE TÓRAX

HALLAZGOS:
Árbol traqueo-bronquial principal permeable, con algunas secreciones en el bronquio fuente derecho. Leve engrosamiento de paredes bronquiales. Bronquiectasias cilíndricas en el segmento superior del lóbulo inferior izquierdo y bronquiolectasias en el segmento basal lateral del lóbulo inferior derecho. Pulmones sin imágenes de condensación ni nódulos sospechosos. Nódulo ovalado cisural derecho de 6 mm, con aspecto del linfonodo intrapulmonar, sin significado patológico y sin cambios de tamaño según informe previo. Mínimo enfisema pulmonar centrolobulillar. Superficies pleurales y pericardio sin alteraciones. Corazón de tamaño normal. Calcificaciones en el anillo mitral. Aorta de trayecto y calibre normal, con calcificaciones parietales. Ateromatosis coronaria izquierda. No se observa linfonodos mediastínicos aumentados de tamaño. Esqueleto torácico sin lesiones traumáticas ni infiltrativas evidentes. Lesión hipodensa hepática de 9 mm en el segmento IV, de aspecto quístico.

IMPRESIÓN:
Mínimo enfisema pulmonar. Bronquiectasias bibasales. Ateromatosis aortocoronaria.